TOMOGRAFÍA COMPUTADA DE TÓRAX
DESCRIPCIÓN DE HALLAZGOS: Artefacto por movimiento respiratorio. Ascenso del hemidiafragma derecho. Vía aérea principal permeable. Atelectasia parcial del lóbulo inferior derecho y algunas opacidades de relleno alveolar en el mismo lóbulo. Leve enfisema paraseptal. Focos de vidrio esmerilado periféricos en el lóbulo superior izquierdo. Leve derrame pleural derecho. Grandes vasos mediastínicos de calibre conservado. Corazón de tamaño normal. Calcificaciones coronarias. No se observa derrame pericárdico. Algunos linfonodos mediastínicos, no mayores de 10 mm. Catéter yugular derecho con extremo distal en vena cava superior. Finas sonda enteral avanzada a abdomen. Proyectil en la región medial del lóbulo inferior derecho, adyacente a la pared posterior de la aurícula izquierda. No se observa lesiones óseas traumáticas o destructivas.
IMPRESIÓN: Leve derrame pleural derecho. Condensación y atelectasia del lóbulo inferior derecho. Focos de vidrio esmerilado del lóbulo superior izquierdo, que pueden ser origen inflamatorio. Leve enfisema pulmonar. Ateromatosis coronaria.